TC de tórax

Antecedentes clínicos de nódulo en lóbulo medio en control. Enfermedad pulmonar intersticial difusa. Se dispone de tomografía computada previa del 19 de octubre del 2017 para comparar. Hallazgos. Tráquea y bronquios de calibre normal, permeables. Ascenso del hemidiafragma derecho. Nódulo vascularizado en lóbulo medio supradiafragmático periférico, que mide 29 mm en la actualidad, previamente 22 mm. (Imagen 164) Evidencia bordes lobulados, con extenso contacto pleural y obliteración de la grasa extrapleural. Se observa una estrecho contacto con el reborde diafragmático, con pérdida del plano de clivaje No determina infiltración costal ni de la musculatura de la pared torácica adyacentes. Nódulo de 8 mm en el aspecto superior del lóbulo medio, que no ha variado respecto del control previo. Granulomas calcificados pulmonares bilaterales, sin cambios. Persiste alteración arquitectura pulmonar caracterizada por retículo subpleural difuso pulmonar bilateral, sin variación. No se han agregado áreas de condensación ni nueva lesiones nodulares pulmonares. Leve enfisema centrolobulillar y paraseptal de predominio ambos lóbulos superiores. No se ha agregado derrame pleural. Corazón de tamaño y configuración normales. Arteria pulmonar de calibre normal. Ateromatosis aortocoronaria y de troncos vasculares supraaórticos. Se han agregado pequeñas adenopatías en hilio pulmonar derecho de 10 mm. Adenopatías paratraqueal derecha de 11 mm y prevascular de 10 mm . No se visualizan adenopatías en hilio pulmonar contralateral. Linfonodo paracardíaco derecho de 4 mm que evidencia discreto mayor tamaño. Múltiples linfonodos retrocrurales sin cambios. No se identifican lesiones óseas destructivas. Suprarrenales sin lesiones categóricas.

Impresión diagnóstica:
Lesión periférica en el lóbulo medio con posible compromiso pleural-diafragmático, de mayor tamaño respecto del control previo, sospechosa de neoplasia. Adenopatías en hilio pulmonar y mediastino derechas. Enfermedad pulmonar intersticial difusa con fibrosis que no ha variado respecto de controles previos. Resto sin cambios.